Informe de TC de tórax

Hallazgos:
Tráquea y bronquios principales permeables. Escasas imágenes de enfisema paraseptal y centrolobulillar en ambos pulmones. En el lóbulo inferior derecho se observa un quiste pulmonar de pared fina de 2.4 cm. Leve condensación subpleural derecha. Moderado neumotórax izquierdo. A este lado se observa un tubo de drenaje pleural que se apoya sobre el hilio izquierdo, no relacionado con el derrame. Condensación del lóbulo inferior izquierdo y de la língula, asociado a disminución de volumen. Derrame pleural izquierdo parcialmente drenado, con evidencias de engrosamiento nodular de la pleura, especialmente en la región inferior visible, en este examen sin uso de contraste endovenoso, lo que puede estar dado por una infiltración neoplásica de ésta. Calcificaciones parenquimatosas basales izquierdas. Moderado derrame pericárdico. Escasas burbujas aéreas en el tejido adiposo epipericárdico. Ateromatosis aórtica y de arterias coronarias. Adenopatía en la ventana aortopulmonar de 1.8 cm de diámetro. Moderado enfisema subcutáneo izquierdo.

Impresión:
Enfisema pulmonar. Hidroneumotórax izquierdo, con evidencias de engrosamiento nodular de la pleura en la región inferior que puede estar dado por infiltración neoplásica. Tubo de drenaje pleural muy cercano y apoyado en el hilio izquierdo, sin relación con el derrame residual. Enfisema subcutáneo izquierdo. Moderado derrame pericárdico. Ateromatosis aórtica y de arterias coronarias.